Tomografía computada de tórax
Hallazgos: Árbol traqueo-bronquial principal permeable. Persiste sin variaciones significativas el enfisema pulmonar moderado de distribución preferente centrolobulillar y predominio lóbulos superiores. Bulas apicales de hasta 28 mm a izquierda. No se identifica focos de condensación ni nódulos. Superficies pleurales y pericardio sin alteraciones. Corazón de tamaño normal. Dilatación de la raíz aórtica hasta 40 mm sin cambios, resto de grandes vasos mediastínicos de trayecto y calibre normales. No se observa linfonodos mediastínicos aumentados de tamaño. Esqueleto torácico sin lesiones de aspecto agresivo. Reservorio de quimioterapia en región pectoral derecha, con extremo de catéter en vena cava superior. Pequeño nódulo tiroideo hipodenso izquierdo.
Impresión diagnóstica: Examen sin evidencia de diseminación torácica de primario conocido. Resto sin variaciones significativas.